Tomografía computada de tórax

Descripción de hallazgos:
Árbol traqueo-bronquial principal permeable. Con secreciones a nivel de traquea distal y bronquio fuente izquierdo. Leve neumotórax derecho Tubo de drenaje ingresando por séptimo espacio intercostal, subpulmonar, con extremo distal paravertebral, y asociado a leve derrame pleural, con contenido denso, posiblemente hemático. No se observan otras imágenes de condensación. Nódulo subpleural derecho de 5 mm en el LM (imagen 97) Corazón de tamaño normal. Pericardio sin alteraciones. Grandes vasos mediastínicos de trayecto y calibre normales. No se observan linfonodos mediastínicos aumentados de tamaño. Material de osteosíntesis con clavos transpediculares y cemento desde T10 a L1. Fractura del cuerpo del esternón en el tercio inferior con leve desplazamiento.

Impresión diagnóstica:
Leve hidroneumotórax derecho, con tubo de drenaje subpulmonar. Nódulo subpleural derecho, de naturaleza indeterminada. Fractura del esternón.